Informe de TC de tórax
Hallazgos: Tráquea y bronquios permeables, de calibre normal. Focos de condensación y vidrio esmerilado bilaterales de predominio superior periférico, y atelectasias posteriores en los lóbulos inferiores. No se observan nódulos mayores de 5 mm. Superficies pleurales normales, sin derrame. Aorta torácica y arteria pulmonar de calibre conservado. Corazón de tamaño normal. Linfonodos hiliares derechos levemente aumentados de tamaño, ganglios mediastínicos de tamaño normal. Hernia hiatal por deslizamiento. No se identifican lesiones óseas. Quistes renales izquierdos.
Impresión: Hallazgos altamente sospechosos de covid19.